TOMOGRAFÍA COMPUTADA DE TÓRAX

HALLAZGOS:
Árbol traqueo-bronquial principal permeable. Alteración de la arquitectura pulmonar caracterizada por engrosamiento reticular del intersticio interlobulillar bilateral, de predominio subpleural sin un claro gradiente apico - basal asociado a bronquiectasias por tracción. Se observan algunas áreas en vidrio esmerilado en la língula y basal posterior derecho, asociado a retículo y algunas dilataciones bronquiales. No se observan focos de condensaciones ni nódulos sospechosos. Quistes a aislados bilaterales, más evidente de ellos en el lóbulo superior derecho de 18 mm. Patrón de atenuación en mosaico sugerente de atrapamiento. Superficies pleurales y pericardio sin alteraciones. Corazón de tamaño normal. Calcificaciones coronarias y valvular aórtica. Grandes vasos mediastínicos de trayecto y calibre normales. Ateromatosis aórtica y de vasos supraaórticos. No se observan linfonodos mediastínicos aumentados de tamaño. Esqueleto torácico sin lesiones traumáticas ni infiltrativas evidentes. Espondilosis multisegmentaria y signos de osteocondrosis.

IMPRESIÓN:
Enfermedad pulmonar intersticial con patrón de neumonitis por hipersensibilidad crónica. Ateromatosis aórtica y coronaria.